TC DE TÓRAX
HALLAZGOS: Árbol traqueo-bronquial principal permeable. No se observa focos de condensación ni nódulos pulmonares de aspecto sospechoso. Nódulos calcificados, uno de 7 mm en el segmento basal posterior del lóbulo inferior izquierdo (imagen 149 y que se controla) y otro de 4 mm en la língula (imagen 124), con características de benignidad. Pequeño nódulo de 3 mm en el segmento lingular (imagen 154), inespecífico. Opacidad poligonal con base en la cisura mayor derecha, con aspecto de un linfonodo intrapulmonar (imagen 138). Superficies pleurales y pericardio sin alteraciones. Corazón de tamaño normal. Grandes vasos mediastínicos de calibre normal. El tronco de la arteria pulmonar mide 22 mm. No se observan linfonodos mediastínicos mayores de 10 mm. Esqueleto torácico sin lesiones óseas traumáticas ni destructivas evidentes. Cambios degenerativos columna dorsal.
IMPRESIÓN: Control de nódulo pulmonar en el lóbulo inferior izquierdo, de aspecto benigno, compatible con granuloma calcificado. Resto del estudio sin hallazgos patológicos significativos.